Informe de TC de tórax
Hallazgos: Vía aérea principal permeable. No se observa nódulos pulmonares mayores de 5 mm. Atelectasia subsegmentaria basal izquierda. No se observa focos de condensación. Engrosamiento pleural basal izquierdo parcialmente calcificado, mide aproximadamente 7 cm en su eje mayor. Corazón de tamaño normal. Pericardio sin alteraciones. Grandes vasos mediastínicos de trayecto y calibre normales. Ateromatosis aortocoronaria calcificada, con placas hipodensas de superficie irregular en la aorta ascendente. Calcificación de las válvulas aórtica y mitral. Linfonodos mediastínicos de tamaño conservado, algunos de ellos presentan calcificaciones, así como en el hilio izquierdo. Esqueleto torácico sin lesiones infiltrativas. Hernia hiatal por deslizamiento con contenido adiposo.
Impresión: Engrosamiento pleural basal izquierdo parcialmente calcificado, inespecífico. Ateromatosis aortocoronaria. Hernia hiatal.